Tomografía computada de tórax

Descripción de hallazgos:
No se observa linfonodos mediastínicos aumentados de tamaño, las adenopatías axilares, cervicales bajas y mediastínicas visualizadas en estudio previo han disminuído de tamaño y ahora corresponden a linfonodos de tamaño normal que no superan los 5 mm. de diámetro corto. Árbol tráqueo-bronquial principal permeable. Grandes vasos mediastínicos de trayecto y calibre normal. Pulmones bien insuflados, sin sombras de condensación ni nódulos. Lineas subpleurales en ambos lóbulos inferiores. No se observa derrame pleural ni neumotorax. Corazón de tamaño normal. Pericardio sin alteración. Foco exostosis con fusion de arco posterior de la sexta y séptima costilla derecha. Reservorio de catéter de quimioterapia en región pectoral izquierda.

Impresión:
Significativa disminución de tamaño de las adenopatías axilares, cervicales inferiores y mediastínicas.